Informe de TC de tórax

Hallazgos:
Examen técnicamente adecuado, con buena opacificación de la arteria pulmonar y sus ramas. No se observan defectos de llene en el árbol arterial pulmonar compatibles con trombos. Tronco de la arteria pulmonar de 25 mm de diámetro. Cámaras cardiacas de tamaño aumentado, con relación VD/VI < 1. Valvulas mitral y aortica Grandes vasos mediastínicos sin alteraciones. No se observan linfonodos mediastínicos aumentados de tamaño. Derrame pleural izquierda de leve cuantía. Superficies pericardio sin alteraciones. Árbol traqueo-bronquial principal permeable. Pulmones adecuadamente insuflados, sin imágenes de condensación ni nódulos. Desviación escoliotica al decúbito, de convexidad a derecha Esqueleto torácico sin lesiones traumáticas ni infiltrativas evidentes. Alamabres de esternorrafia, continuos sin signos de fractura

Impresión:
Examen sin evidencias de tromboembolismo pulmonar. Leve derrame pleural izquierdo Aumento de tamaño cardiaco